Hallazgos: Árbol tráqueo-bronquial principal permeable. Pulmones bien insuflados, sin imágenes de condensación ni nódulos sospechosos. Pericardio y superficie pleural sin alteraciones. Grandes vasos mediastínicos de trayecto y calibre normales. Pequeñas placas ateromatosas hipodensas en aorta descendente. No se observa linfonodos mediastínicos aumentados de tamaño. Corazón de tamaño normal. Cambios postquirúrgicos en unión gastroesofágica, con deslizamiento de la funduplicatura hacia el tórax. Leve engrosamiento parietal del esófago distal de aspecto edematoso. Dos adenopatías en situación paraesofágica de hasta 12 mm, adyacentes al saco herniario. Esqueleto torácico sin lesiones de aspecto infiltrativo ni destructivas evidentes. Cambios degenerativos en columna dorsal.
Impresión: Leve ateromatosis aórtica. Hernia hiatal y cambios post quirúrgicos de funduplicatura. Adenopatías paraesofágicas.